DESCRIPCIÓN DE HALLAZGOS: Vía aérea principal permeable, secreciones en el lumen de la tráquea. Leve enfisema pulmonar paraseptal. No se observa nódulos pulmonares sospechosos ni focos de condensación. Tampoco derrame pleural. Grandes vasos mediastínicos permeables y de calibre normal. Corazón de tamaño normal. No se observa derrame pericárdico. No se identificaron adenopatías ni lesiones óseas de carácter agresivo. Hernia diafragmática posterior derecha con contenido adiposo, sin signos de complicación. En las partes blandas de la pared torácica no se observan colecciones ni procesos expansivos.
IMPRESIÓN: Leve enfisema pulmonar.